TC de tórax

Hallazgos:
Árbol traqueo bronquial principal permeable. Tubo traqueal con extremo distal a 24 mm de la carina. Atelectasia pasiva de ambos lóbulos inferiores. No se observa derrame pleural. Corazón de tamaño normal. No se observa derrame pericárdico. Grandes vasos mediastínicos de trayecto y calibre normales. Ateromatosis calcificada en aorta ascendente y descendente. Linfonodo mediastínico paratraqueal inferior izquierdo de 10 mm. Esqueleto torácico sin lesiones traumáticas ni destructivas.

Impresión diagnóstica:
atelectasia pasiva extensa de lóbulos inferiores.